Descripción de hallazgos: Árbol traqueo-bronquial principal permeable. Han reaparecido múltiples focos de condensación bilaterales y opacidades en vidrio esmerilado, de predominio periférico y peribroncovascular, algunos de distribución perilobulillar, en diferentes ubicaciones respecto de examen de mayo de 2016, asociadas a engrosamiento y dilatación bronquial de mayor severidad en los segmentos superiores. No se observa derrame pleural ni neumotórax. No se identifica nódulos pulmonares sospechosos. Corazón de tamaño normal. No se observa derrame pericárdico. Grandes vasos mediastínicos de trayecto y calibre normales. Adenopatías paratraqueales derechas, subaórticas, paraaórticas, subcarinales e hiliares de hasta 11 mm de diámetro. Resto del examen sin cambios significativos.
Impresión: Focos de condensación y opacidades en vidrio esmerilado bilaterales, que dado su morfología y comportamiento temporal son compatibles con neumonía organizada. Adenopatías mediastínicas e hiliares.